TC de tórax

Hallazgos:
Tráquea y bronquios principales permeables, de calibre normal. En segmentos apical del lóbulo superior derecho, lateral del lóbulo medio, anterior del lóbulo superior izquierdo y língula inferior se observa nódulos centrolobulillares pequeños y pequeños focos de condensación periféricos. Otro pequeño foco de relleno alveolar periférico en el segmento basal posterior del lóbulo inferior derecho. Banda atelectásica en el segmento basal lateral del lóbulo inferior derecho. No se observa derrame pleural ni neumotórax. No se observa linfonodos mediastínicos mayores de 10 mm. Grandes vasos mediastínicos de trayecto y calibre normal. Ateromatosis aórtica, con placas calcificadas. Corazón de tamaño normal. Cambios degenerativos en columna vertebral. No se observa lesiones óseas infiltrativas.

Impresión diagnóstica:
Pequeños focos de condensación y signos de bronquiolitis bilaterales. Ateromatosis aórtica.